TC de tórax
Hallazgos: Nódulo de 3 mm en el segmento posterior del lóbulo inferior izquierdo. Nódulo de 5 mm en el segmento lingular inferior. Bandas lineales de aspecto atelectásico en el lóbulo inferior izquierdo. Superficies pleurales normales. Grandes vasos de configuración y calibre conservado. Ateromatosis aórtica. Corazón de tamaño normal. No se observa linfonodos hiliares o mediastínicos aumentados de tamaño. Moderada dilatación esofágica con contenido aéreo y alimentario en su interior, con disminución abrupta del calibre a nivel de unión esófago gástrica con aspecto de una acalasia. Glándulas suprarrenales normales.
Impresión diagnóstica: Pequeños nódulos pulmonares izquierdos de aspecto tomográfico indeterminado. Signos tomográficos de acalasia esofágica.